TC de tórax

Hallazgos:
Tráquea y bronquios principales permeables. Leve engrosamiento bronquial y discreta dilatación bronquiolar en el lóbulo medio. No se observa imágenes de condensación. Densidades reticulares periféricas subpleurales en bases pulmonares, con leve predominio a izquierda, asociado a bronquiolectasias por tracción y tenue vidrio esmerilado. No se observa panalización. Estos cambios han permanecido relativamente estables en su extensión respecto de examen previo y que comprometen menos de 20% del parénquima pulmonar. Pequeños nódulos pulmonares de 3 mm en el segmento anterior del lóbulo superior derecho y en segmento lateral del lóbulo medio (imagen 168), inespecíficos, no presentes en examen previo. Grandes vasos mediastínicos de calibre y trayecto normales. El tronco de la arteria pulmonar mide 28 mm. Pericardio sin alteraciones. No se observa derrame pleural. No se identifica adenopatías mediastínicas. Esqueleto torácico sin lesiones de aspecto traumático ni destructivo. Pequeña hernia hiatal por deslizamiento.

Impresión diagnóstica:
Enfermedad intersticial fibrótica secundaria a enfermedad de base, estable. Pequeños nódulos pulmonares derechos, inespecíficos, no evidentes en examen previo. Hernia hiatal.